INFORME DE TC DE TÓRAX

HALLAZGOS:
Árbol traqueo-bronquial principal permeable. Opacidades en vidrio esmerilado bilaterales distribuidas en forma difusa, preferentemente en ambos lóbulos inferiores, donde se acompaña de engrosamiento septal, constituyendo un patrón "en empedrado". Focos de relleno alveolar bibasales, el de mayor tamaño en el segmento posterior del LII. Nódulo de 6 mm en el segmento medial del lóbulo medio (imagen 34). Superficies pleurales y pericardio sin alteraciones. Corazón de tamaño normal. Grandes vasos mediastínicos de trayecto y calibre normales. No se observan linfonodos mediastínicos aumentados de tamaño. Esqueleto torácico sin lesiones traumáticas ni infiltrativas evidentes. Asimetría de la pared torácica dada por ausencia del músculo pectoral derecho.

IMPRESIÓN DIAGNÓSTICA:
Opacidades difusas en vidrio esmerilado y focos de consolidación en lóbulos inferiores, sugerentes de proceso inflamatorio - infeccioso, compatible con diagnóstico de sospecha. Ausencia de musculatura pectoral derecha, que pudiese estar en contexto de un síndrome de Poland.